TC DE TÓRAX
DESCRIPCIÓN DE HALLAZGOS: Árbol traqueo-bronquial principal permeable. Pulmones sin imágenes de condensación. Opacidad en vidrio esmerilado en el segmento apico-posterior del LSI de 9 mm de diámetro mayor (imagen 74/313). Nódulo sólido de 3 mm en el segmento basal lateral del LID (imagen 156). Atelectasias subsegmentarias en el segmento medial del lóbulo medio y segmentos basales posteriores de ambos lóbulos inferiores. Superficies pleurales y pericardio sin alteraciones. Corazón de tamaño normal. Grandes vasos mediastínicos de trayecto y calibre normales. Placas de ateroma calcificadas en el arco aórtico y arterias coronarias. No se observan linfonodos mediastínicos aumentados de tamaño. Pequeña hernia hiatal por deslizamiento. Esqueleto torácico sin lesiones. Nódulo en el lóbulo tiroideo izquierdo.
IMPRESIÓN DIAGNÓSTICA: Nódulo pulmonar sólido en el segmento basal lateral del LID, de aspecto inespecífico. Ateromatosis aorto-coronaria. Nódulo tiroideo izquierdo. Hernia hiatal.